TC de tórax

Hallazgos:
Se confirma acuñamiento anterior y fractura de T6. Tráquea y bronquios principales permeables, de calibre normal. Parénquima pulmonar de estructura normal. Se observa foco de condensación de 19 mm. en el segmento posterior del lóbulo superior derecho , de aspecto nodular y espiculado, y en el segmento medial del lóbulo medio, con marcada disminución de volumen y distorsión de lúmenes bronquiales. Atelectasias bibasales. Varios nodulos del lóbulo superior derecho, parcialmente calcificados, algunos bifurcados posiblemente broncoceles. No se observa derrame pleural. Grandes vasos de trayecto normal. La aorta descendente mide 35 mm. y la descendente mide 28 mm. El tronco de la arteria pulmonar mide 29 mm. Corazón de tamaño normal. Pericardio sin alteraciones. Aorta presenta calcificaciones parietales. Algunos linfonodos mediastínicos calcificados. El resto de los linfonodos hiliares y parietales normales.

Impresión diagnóstica:
Fractura flexocompresiva dorsal. Condensación nodular en LSD, se sugiere controlar y de persistir en 6 a 8 semanas considerar sospechosa. condensación atelectásica en el lóbulo medio. Ateromatosis aórtica. Atelectasias basales bilaterales.